Tomografía computada de tórax
Hallazgos: Árbol traqueo-bronquial principal permeable. Pulmones adecuadamente insuflados. Nódulos centrolobulillares, algunos en configuración de "árbol en brote", asociado a opacidades en vidrio esmerilado en el segmento lingular superior e inferior. En menor medida, área de similares características en el segmento basal lateral izquierdo. En estas localizaciones hay incipientes focos de condensación. Superficies pleurales y pericardio sin alteraciones. Corazón de tamaño normal. Grandes vasos mediastínicos de trayecto y calibre normales. No se observan linfonodos mediastínicos aumentados de tamaño. Esqueleto torácico sin lesiones traumáticas ni infiltrativas evidentes.
Impresión: Enfermedad de la vía aérea pequeña sugerente de bronquiolitis en la língula y en el segmento basal lateral izquierdo, con zonas de atenuación en vidrio esmerilado y condensación de aspecto inicial.